DESCRIPCIÓN DE HALLAZGOS:
Examen técnicamente adecuado, con buena opacificación de la arteria pulmonar y sus ramas. Múltiples defectos de llene en el árbol arterial pulmonar, en los segmentos anterior y posterior del lóbulo superior derecho, segmentos anterior, lateral y posterior del lóbulo inferior derecho y todos los segmentos de los lóbulos superior e inferior del izquierdo, compatibles con trombos. Tronco de la arteria pulmonar de 29 mm de diámetro. Cámaras cardiacas de tamaño conservado, con relación VD/VI menor a 1. Grandes vasos mediastínicos sin alteraciones. Múltiples adenopatías heterogéneas, paratraqueales, prevasculares subcarinales e hiliares, formando un conglomerado a derecha de hasta 48 mm, el cual disminuye de calibre el bronquio fuente y los bronquios segmentarios, asociada a una atelectasia completa del lóbulo medio. También se observan adenopatías supraclaviculares y cervicales bajas de hasta 12 mm. Masa de aspecto neoplásica heterogénea en los segmentos apical y posterior del LSD, de 31 mm. Además se observa otro nódulo, probablemente secundario, en el segmento apical del LSD, de 8 mm. Dos nódulos sólidos de 3 mm en los segmentos lingular del LSI y posterior del LII. Engrosamiento del intersticio axial y periférico del pulmón derecho, asociado a múltiples nódulos de distribución perilinfática y moderado derrame pleural derecho. Corazón de tamaño normal. No se observa derrame pericárdico. Esqueleto torácico sin lesiones evidentes. En cortes abdominales se observan adenopatías retroperitoneales, la mayor de ellas de 23 mm en el tronco celíaco. Además se observan al menos cinco lesiones hipodensas hepáticas.

IMPRESIÓN DIAGNÓSTICA:
Tromboembolismo pulmonar multisegmentario, sin signos de sobrecarga ventricular derecha. Masa de aspecto neoplásico en el lóbulo superior derecho, asociado a signos de linfangitis carcinomatosa derecha con moderado derrame pleural ipsilateral, nódulos satélites bilaterales, adenopatías cervicales, retroperitoneales, mediastínicas e hiliares, las cuáles determinan atelectasia competa del lóbulo medio y lesiones hipodensas hepáticas.